TC de tórax

Descripción de hallazgos:
Árbol traqueo-bronquial principal permeable. Atelectasias subsegmentarias hacia el segmento medial del lóbulo medio, del segmento lingular inferior y hacia los segmentos basales. No se observa imágenes de condensación. La imagen nodular mixta del LSI se ha resuelto. Nódulo pulmonar subpleural de 4 mm, en el segmento apical del lóbulo superior derecho (imagen 102, serie 1), sin cambios al comparar con examen del año 2017. Superficies pleurales y pericardio sin alteraciones. Corazón de tamaño normal. Grandes vasos mediastínicos de trayecto y calibre normales. Ateromatosis cálcica aortica, vasos supraaorticos y de las arterias coronarias. No se observan linfonodos mediastínicos aumentados de tamaño. Osteopenia difusa. Fractura por aplastamiento de los cuerpos vertebrales D5-D6 y disminución de altura de la plataforma superior de L2 y L3 En las imágenes del hemiabdomen superior visible se observa quistes renales bilaterales, mayor a derecha.

Impresión diagnóstica:
Se ha resuelto la imagen nodular superior izquierda. Finas atelectasias subsegmentarias bilaterales. Ateromatosis cálcica aórtica, vasos supraorticos y de las arterias coronarias.